Informe de TC de tórax

Hallazgos:
Vía aérea principal permeable. No se observan imágenes de condensación ni nódulos pulmonares mayores de 5 mm. Superficies pleurales y pericardio sin alteraciones. Corazón de tamaño normal. Grandes vasos mediastínicos de calibre conservado. Algunas placas de ateroma hipodensas en la aorta descendente. No se identifican adenopatías mediastínicas, axilares ni en las cadenas mamarias internas. Esqueleto torácico sin evidencia lesiones infiltrativas. Leve acuñamiento del cuerpo vertebral de T6, sin cambios.

Impresión diagnóstica:
Examen sin signos de diseminación torácica de primario conocido.